Informe de TC de tórax
Hallazgos: Árbol traqueo bronquial principal permeable. No se observan imágenes de condensación, ni nódulos de aspecto sospechoso. Leve derrame pleural derecho y laminar a izquierda. Atelectasia subsegmentaria pasiva basal derecha. Corazón de tamaño normal. No se observa derrame pericárdico. Grandes vasos mediastínicos de trayecto y calibre normal. El tronco de la arteria pulmonar, mide 26 mm. Adenopatías supraclaviculares, paratraqueales derecha, subaórticas prevasculares e hiliares bilaterales de hasta 20 mm. Adenopatías retrocrurales de hasta 10 mm. Adenopatía cervical inferior izquierda de 10 mm. Hernia hiatal por deslizamiento con ascenso de contenido adiposo principalmente. No se observan lesiones óseas destructivas.
Impresión: Adenopatías supraclaviculares, cervicales inferiores y mediastínicas de aspecto neoplásico. Hernia hiatal por deslizamiento. Derrame pleural bilateral de mayor cuantía a derecha.